Informe de TC de tórax

Descripción de hallazgos:
Tráquea y bronquios principales permeables. Secreciones en tráquea distal y bronquio fuente derecho. Leve engrosamiento parietal bronquial difuso. Ascenso de la cúpula frénica derecha. Bandas atelectásicas basales derechas. Atenuación en mosaico pulmonar bilateral, con focos parcheados de vidrio esmerilado bilaterales, con predominio en los lóbulos inferiores y língula. No se observa bronquiectasias por tracción ni panalización. Enfisema pulmonar paraseptal leve y mínimo centrolobulillar. No se identifican focos de condensación ni nódulos pulmonares de carácter sospechoso. No se observa derrame pleural ni pericárdico. Corazón de tamaño normal. Grandes vasos mediastínicos permeables y de calibre conservado. Ateromatosis aórtica con placas calcificadas y no calcificadas. Conglomerados adenopáticos supraclavicular izquierdo y otro que abarca los grupos prevascular izquierdo, paraaórtico y subaórtico, de aproximadamente 8,6 x 3,5 cm en sus mayores dimensiones en el plano axial. Adenopatías paraesofágicas derechas, del ligamento pulmonar izquierdo e intercostales derechas de hasta 16 mm. El conglomerado supraclavicular izquierdo comprime las venas yugular interna e innominada ipsilaterales y el lóbulo izquierdo de la glándula tiroides. Numerosas adenopatías dispuestas en conglomerados mesentéricas y retroperitoneales. Lesión nodular suprarrenal derecha de 28 mm de longitud, con densidad de 33 UH. Pequeñas lesiones focales hepáticas hipodensas, no caracterizable por su tamaño. Fracturas con signos de consolidación en los 7° y 8°arcos costales anteriores derechos.

Impresión:
Vidrio esmerilado bilateral, que puede ser de origen inflamatorio o reflejar enfermedad pulmonar difusa. Enfisema pulmonar. Ateromatosis aórtica. Nódulo suprarrenal derecho, inespecífico.